TC de tórax
Hallazgos: Examen técnicamente adecuado, con buena opacificación de la arteria pulmonar y sus ramas. Se identifican múltiples defectos de llene centrales desde la bifurcación de las ramas principales del tronco de la arteria pulmonar y que se extienden hacia prácticamente la totalidad de las ramas lobares, segmentarias y algunas subsegmentarias en forma bilateral. En su mayoría si bien corresponden a trombos parciales, también se observa oclusión de algunas ramas subsegmentarias en segmentos anterior del LSD y segmento basal posterior del LID. Tronco de la arteria pulmonar de 25 mm de diámetro. Resto de los grandes vasos mediastínicos permeables y de calibre normal. Dilatación de cámaras cardíacas derechas, con relación VD/VI > 1. Calcificaciones en arterias coronarias. No identifico linfonodos mediastínicos aumentados de tamaño. Superficies pleurales y pericardio sin alteraciones. Árbol traqueo-bronquial principal permeable. Pulmones adecuadamente insuflados, sin imágenes de condensación ni nódulos sospechosos. Atelectasias subsegmentarias bibasales. Esqueleto torácico sin lesiones.
Impresión: Tromboembolismo pulmonar agudo central y segmentario bilateral con signos de sobrecarga del VD y alta carga embòlica. Ateromatosis cálcica de arterias coronarias.